Informe de TC de tórax

Antecedentes:
Enfermedad pulmonar difusa. Nódulos pulmonares. No se cuenta con estudios previos para comparar.

Descripción de hallazgos:
Artefactos de movimiento en la regiones basales que limitan parcialmente la evaluación. Tráquea y bronquios permeables, de calibre conservado. Signos enfermedad pulmonar intersticial caracterizado por opacidades lineales e interfases irregulares de predominio cortical periférico asociado bronquiectasias por tracción. No se observa panalización, signo de atrapamiento aéreo por focos de condensación. En el parénquima pulmonar se observan varios nódulos pulmonares, de hasta 6 mm de diámetro. En el lóbulo inferior izquierdo así medial y posterior se observa un foco de engrosamiento bronquial y dilatación asociado a aumento atenuación en vidrio esmerilado y opacidades nodulares peribronquiales, aspecto inflamatorio. No se observa derrame pleural. Aorta torácica y arteria pulmonar de calibre conservado. Aterosclerosis aórtica y coronaria. Corazón de tamaño normal. Linfonodos mediastínicos e hiliares levemente aumentados de tamaño. Estructura ósea sin lesiones.

Impresión diagnóstica:
Hallazgos compatibles con enfermedad pulmonar intersticial con patrón de posible UIP. Foco de aspecto inflamatorio bronquial y peribronquial en el lóbulo inferior izquierdo. Nódulos pulmonares bilaterales de naturaleza indeterminada.